Informe de TC de tórax

Hallazgos:
Vía aérea principal permeable. Nódulo de 10 mm en el segmento basal medial del lóbulo inferior derecho (imagen 201). Impactaciones mucosas dispersas bilaterales. Atelectasias subsegmentarias bibasales. No se observan focos de condensación. No se observa derrame pleural ni pericárdico. Corazón de tamaño normal. Grandes vasos del mediastino de calibre conservado. Ateromatosis aórtica. Arteria subclavia derecha aberrante como variante anatómica. Linfonodos del mediastino de tamaño normal. No se observan lesiones infiltrativas en el esqueleto torácico.

Impresión:
Impactaciones mucosas dispersas bilaterales. Atelectasias subsegmentarias bibasales. Nódulo pulmonar basal derecho. Ateromatosis aórtica.